Tomografía computada de tórax
Hallazgos: Árbol traqueo-bronquial principal permeable. Leve engrosamiento de paredes bronquiales. Opacidades en vidrio esmerilado centrolobulillares en los lóbulos inferiores con algunos focos de relleno alveolar peribronquiales, estos últimos más destacados en el segmento superior del lóbulo inferior derecho. Bandas atelectásicas basales izquierdas. También se observan algunas opacidades peribronquiales en vidrio esmerilado en el segmento posterior del lóbulo superior derecho. No se identifican nódulos sospechosos. Superficies pleurales normales Corazón de tamaño normal. Grandes vasos mediastínicos de trayecto y calibre normales. No se observan linfonodos mediastínicos aumentados de tamaño. Esqueleto torácico sin lesiones destructivas, múltiples nódulos de Schmorl en la columna dorsolumbar.
Impresión: Opacidades en vidrio esmerilado y de relleno alveolar bilaterales de aspecto inflamatorio - Infeccioso. Su distribución podría plantear fenómenos aspirativos.